HALLAZGOS:
Árbol traqueo-bronquial principal permeable. Pulmones adecuadamente insuflados, sin imágenes de condensación ni nódulos sospechosos. Superficies pleurales y pericardio sin alteraciones. Corazón de tamaño normal. Grandes vasos mediastínicos de trayecto y calibre normales. Impresiona existir leve engrosamiento parietal en las paredes de los troncos supraaórticos, en particular del tronco braquiocefálico derecho. Menor calibre difuso de ambas arterias subclavias sin cambios. No se observan linfonodos mediastínicos aumentados de tamaño. Esqueleto torácico sin lesiones de aspecto agresivo. Costilla cervical derecha como variante.

IMPRESIÓN DIAGNÓSTICA:
Examen sin evidencia de neumonía. Posible engrosamiento inflamatorio de la pared de los vasos supraaórticos que se sugiere estudiar dirigidamente con angioTC. Disminución de calibre de arterias subclavias sin cambios.